TOMOGRAFÍA COMPUTADA DE TÓRAX

HALLAZGOS:
Examen con artefacto de movimiento respiratorio, lo que dificulta su interpretación. Árbol traqueobronquial principal permeable. Foco de relleno alveolar que compromete gran parte del lóbulo inferior derecho, el cual está casi completamente atelectásico; dicho foco realza en fase contrastada, se extiende desde el hilio hasta contactar las cisuras y la superficie diafragmática y presenta un área redondeada hipodensa de 14 mm. En contacto con el foco antes descrito, pero en el lóbulo medio, se observa una imagen nodular de broncograma aéreo que mide 12 x 10 x 19 mm, de bordes irregulares. No se observa derrame pleural. Engrosamiento pleural basal posterior y lateral en el lóbulo inferior izquierdo. Corazón aumentado de tamaño, pericardio sin alteraciones. Grandes vasos mediastínicos de calibre y trayecto conservados, con mínimas calcificaciones en arco aórtico. Linfonodos mediastínicos de tamaño normal. Linfonodos cervical inferior izquierdo de 14 mm. Espondilosis dorsal. No se observa lesiones óseas infiltrativas. Colelititasis. Quiste renal derecho cortical de 10 mm.

IMPRESIÓN:
Foco de relleno alveolar del LID, que puede corresponder a una lesión neoplásica o inflamatoria. Nódulo del lóbulo medio de naturaleza indeterminada. Engrosamiento pleural basal izquierdo. Cardiomegalia leve. Colelitiasis.